Hallazgos: Árbol traqueo-bronquial principal permeable. No se observan imágenes de condensación ni nódulos. Superficies pleurales y pericardio sin alteraciones. Grandes vasos mediastínicos de calibre y trayecto normales. Corazón de tamaño normal. No se observan linfonodos mediastínicos ni hiliares aumentadas tamaño. Leve irregularidad ósea inespecífica en el aspecto lateral de la quinta costilla derecha sin aumento de partes blandas.
Impresión diagnóstica: Examen sin hallazgos significativos. Leve irregularidad inespecífica en la quinta costilla derecha.